Informe de TC de tórax
Hallazgos: Vía aérea principal permeable. Masa redondeada de aproximadamente 61 x 57 mm en el lóbulo inferior derecho, (media 61 x 53 mm a ese nivel), con calcificaciones puntiformes irregulares en su espesor. Amputa los bronquios subsegmentarios basales. Se asocia a disminución de volumen de dicho lóbulo. Atelectasia parcial del lóbulo medio. Pequeños nódulos pulmonares menores de 4 mm, la mayoría por fenómenos de impactación mucosa. Derrame pleural derecho de moderada cuantía (laminar en control previo). Aumento de grosor de la pleura parietal. No se observa derrame pleural a izquierda. Aorta con algunas placas de ateroma parcialmente calcificadas parietales. Tronco de la arteria pulmonar de calibre normal. Corazón de tamaño conservado, con signos de cirugía de revascularización miocárdica. Calcificaciones en arterias coronarias. Calcificaciones miocardicas en el apex del VI. Linfonodos paratraqueales derechos de hasta 10 mm (no han variado de tamaño) Área hipodensa en la periferia del bazo, asociado a algunas calcificaciones (sin variaciones). Suturas metálicas de esternotomía continuas.
Impresión: Masa pulmonar derecha de aspecto neoplásico, con discreto crecimiento respecto a imágenes de marzo del 2013. Aumento del derrame pleural derecho, con imágenes de aumento de grosor de la pleural parietal. Ateromatosis cálcica aórtica y de arterias coronarias. Linfonodos mediastinicos sin variaciones.